Hallazgos: Examen técnicamente limitado, con buena opacificación del troco de la arteria pulmonar hasta las ramas principales y segmentarias, donde no se observan defectos de llene que sugieran trombos. No se logra adecuada opacificación de ramas subsegmentarias. Tronco de la arteria pulmonar de 32 mm de diámetro. Corazón aumentado de tamaño, con relación VD/VI < 1. Ateromatosis calcificada coronaria, aórtica y calcificaciones en el plano valvular aórtico. Grandes vasos mediastínicos de trayecto normal. Reflujo del medio de contraste a vena yugular interna izquierda, vena ácigos e intercostales y venas hepáticas. No se observan linfonodos mediastínicos aumentados de tamaño. Clips quirúrgicos en mediastino anterior. Moderado derrame pleural derecho y leve derrame pleural izquierdo. Calcificaciones pleurales bilaterales. Pericardio sin alteraciones. Tráquea y bronquios principales permeables. No se identifica imágenes de condensación ni nódulos mayores de 5 mm. Engrosamiento septal liso y peribroncovascular central bilateral, sugerente de edema. Atelectasias segmentarias y subsegmentarias bilaterales de mayor magnitud del lóbulo inferior derecho. Esqueleto torácico sin lesiones traumáticas ni destructiva evidente Alambres de esternotomía bien alineados, sin fractura. Imagen de aspecto nodular abdominal con contenido denso.
Impresión: Examen técnicamente limitado, sin evidencia de tromboembolismo pulmonar en segmentos arteriales pulmoanres evluables. Dilatación del tronco de arteria pulmonar. Cardiomegalia y discreta congestión pulmonar. Ateromatosis aórtica y coronaria. Moderado derrame pleural derecho y leve derrame pleural izquierdo. Atelectasias segmentarias y subsegmentarias bilaterales.